TC de tórax
Hallazgos: Se obtuvo adecuada representación del tronco y las ramas de la arteria pulmonar, si bien la evaluación del nivel segmentario se encuentra limitada por artefactos de movimiento respiratorio. El tronco de la arteria pulmonar es de calibre normal y se demuestra adecuada permeabilidad hasta el nivel segmentario. Aorta torácica de calibre normal, con algunas placas de ateromas calcificadas sin evidencias de disección. Corazón de tamaño normal. No observo alteraciones pericárdicas. Extensas calcificaciones coronarias. Conglomerado de adenopatías mediastínicas en ubicación paratraqueal superior derecha, con un diámetro total de unos 3 cm y aumento de la atenuación del tejido adiposo perinodal. También se observa algunos linfonodos aumentados de tamaño en ubicación paratraqueal inferior y subcarinal, de hasta 10 mm de diámetro. Adenopatía paracardiaca derecha de 9 mm. Adenopatia en la cadena yugular inferior derecha de 10 mm. En los cortes que incluyen abdomen muestran múltiples adenopatías en torno a la emergencia del tronco celíaco.
Impresión: Múltiples adenopatías mediastínicas, cervicales y abdominales. Destacando un conglomerado en ubicación paratraqueal superior derecha. No observo evidencias de tromboembolismo pulmonar. Ateromatosis calcificada aórtica y coronaria.